TC de tórax

Hallazgos:
Aumento considerable del derrame pleural izquierdo y leve a derecha. Condensación global y disminución de volumen del lóbulo inferior izquierdo, posiblemente secundario a atelectásica pasiva por el derrame pleural. En el control previo, el componente atelectásico era menos marcado y el segmento superior de este lóbulo se observaba respetado. Condensación periférica en segmentos basales del lóbulo inferior derecho, sin cambios con respecto a examen previo, posiblemente también por atelectasia pasiva. Banda atelectásica lingular. Se han hecho menos evidentes las áreas en vidrio esmerilado de los lóbulos superiores y han desaparecido las opacidades en árbol en brote mencionadas en relación a los segmentos posteriores. Árbol tráqueo-bronquial principal permeable. Grandes vasos mediastínicos de trayecto y calibre normal, con algunas placas calcicas parietales a nivel del arco aórtico. No se observa linfonodos mediastínicos mayores a 10 mm. Corazón de tamaño normal. Linea venosa en vena cava superior.

Impresión:
Aumento del derrame pleural bilateral. Focos de condensación con componente atelectásico en ambos lóbulos inferiores, mayor a izquierda.